TC DE TÓRAX

HALLAZGOS:
Tráquea y bronquios principales permeables, de calibre normal. Pulmones adecuadamente insuflados. Sin condensación, derrame pleural ni neumotórax. No se observan linfonodos mayores de 10 mm. Corazón de tamaño normal. Sin derrame pleural. Grandes vasos mediastínicos de trayecto y calibre normal. Cambios degenerativos de columna vertebral. Esqueleto torácico sin lesiones infiltrativas.

IMPRESIÓN:
Sin hallazgos de significado patológico.